Tomografía computada de tórax

Descripción de hallazgos:
Corazón de tamaño normal. Placa de ateroma en la aorta y en las coronarias. Pericardio de grosor normal, sin derrame. Cambios postquirúrgicos en el mediastino anterior. Suturas metálicas esternales. Aumento de densidad del tejido celular subcutáneo en la región pre-esternal. No se observa colecciones ni gas en le interior de la cicatriz quirúrgicas. Corchetes metálicos en la piel. Linfonodos mediastínicos levemente aumentados de tamaño, reactivos. No se observa focos de condensación pulmonar. Superficies pleurales normales.

Impresión:
Cirugía de revascularización miocárdica. Cambios postquirúrgicos en el mediastino y la pared torácica. No se observa colecciones profundas ni superficiales.